Descripción de hallazgos: Tráquea y bronquios permeables, de calibre conservado. Pulmones hipoinsuflados. Derrame pleural bilateral mayor a derecha. En este ultimo lado, se asocia a engrosamiento pleural de contorno liso. Condensación en ambos lóbulos inferiores y en el lóbulo medio asociado al derrame. Corazón de tamaño normal. La aorta ascendente mide 38 mm y la descendente 29 mm. El tronco de la arteria pulmonar mide 35 mm. Derrame pericárdico laminar. Linfonodos mediastínicos sin alteraciones. Vía venosa con extremo distal dirigido hacia la vena mamaria izquierda.
Impresión: Derrame pleural bilateral mayor a derecha. Condensación basal asociada al derrame Aumento de calibre del tronco de la arteria pulmonar.